Tomografía computada de tórax

Hallazgos:
Tráquea y bronquios principales permeables y de calibre normal. En el parénquima no se observan focos de condensación. Nódulo de 6 mm de aspecto tomográfico indeterminado en el segmento anterior del lóbulo superior derecho. No se observan otros nódulos. Superficies pleurales normales. Grandes vasos de configuración y calibre conservado. Corazón de tamaño normal. Catéter venoso con extremo en aurícula. No se observan linfonodos mediastínicos o hiliares aumentados de tamaño. Extensa circulación colateral en la región superior del tórax.

Impresión diagnóstica:
Examen sin evidencias de neumonia. Nódulo pulmonar en el lóbulo pulmonar derecho que no estaba presente en examen previo, de aspecto tomográfico indeterminado. Circulación colateral de la región superior del tórax por obstrucción venosa izquierda.